Tomografía computada de tórax

Descripción de hallazgos:
Árbol tráqueo-bronquial principal permeable. Grandes vasos mediastínicos de trayecto y calibre normal. Nodulo calcificado de 3 mm en el segmento posterior del lobulo superior derecho. Nodulo paracisural de 3 mm en el segmento lingular. No se observa derrame pleural. No se observa linfonodos mediastínicos aumentados de tamaño. Corazón de tamaño normal.

Impresión diagnóstica:
Nodulo pulmonar calcificados de aspecto benigno. Nodulo pulmonar de naturaleza indeterminada en la língula. /addendum 2/16/2011 Addendum escrito por: Addendum: El nodulo parcisural de 3 mm de la língula ya era visible en tomografía computada previa de marzo del 2010 y no presenta cambios.